INFORME DE TC DE TÓRAX
HALLAZGOS: Árbol traqueo-bronquial principal permeable. Engrosamiento bronquial. No se observan focos de condensación ni nódulos sospechosos. Superficies pleurales y pericardio sin alteraciones. Corazón de tamaño normal. Calcificaciones coronarias. Tronco de la arteria pulmonar levemente dilatado, mide 30 mm. Resto de grandes vasos mediastínicos de trayecto y calibre normales. Leve calcificación parietal aórtica y de vasos supraaórticos. No se observan linfonodos mediastínicos ni axilares aumentados de tamaño. Esqueleto torácico sin lesiones infiltrativas ni traumáticas. Marcado radiopaco en mama derecha.
IMPRESIÓN: Ateromatosis aórtica, supraaórtica y coronaria. Leve dilatación del tronco de la arteria pulmonar.